Tomografía computada de tórax
Hallazgos: Árbol traqueo bronquial permeable. No se observan imágenes de condensación ni nódulos pulmonares mayores de 3 mm. Corazón de tamaño normal. Grandes vasos mediastínicos de trayecto y calibre normales. No se observa linfonodos mediastínicos mayores de 10 mm. Linfonodos paraesofágicos derechos de hasta 8 mm. Superficie pleurales y pericárdica de aspecto conservado. Várices en esófago distal. Cambios degenerativos de la columna dorsal. Fracturas costales del 7mo, 8vo y 9no arcos anteriores izquierdos de aspecto antiguo.
Impresión: Examen sin evidencias de diseminación de primario conocido.